TC de tórax

Hallazgos:
Árbol traqueo bronquial principal permeable. Algunos focos en vidrio esmerilado por hipoinsuflación (desaparecen en posición prono). No se observan focos de condensación. No se observa nódulos de aspecto sospechoso. Grandes vasos mediastínicos de trayecto y calibre normales. Corazón de tamaño normal. No se observa derrame pericárdico. No se observa engrosamientos ni derrame pleural. No se observa linfonodos mediastínicos ni hiliares aumentados de tamaño. Esqueleto óseo torácico sin lesiones traumáticas ni destructivas.

Impresión:
Control de cáncer de tiroides operado sin evidencia de diseminación torácica.